Informe de TC de tórax
Hallazgos: Catéter venoso yugular izquierdo con su extremo en el tronco venoso braquiocefálico izquierdo. Árbol traqueo-bronquial principal permeable. En el pulmón derecho se lentifica múltiples opacidades en vidrio esmerilado y focos de relleno de alveolar de distribución peribroncovascular, mayores en el LID, confluentes. Moderado a severo derrame pleural izquierdo, sin signos de tabicación. Atelectasia pasiva lobar inferior izquierda y del segmento lingular inferior. Pericardio sin alteraciones. Corazón de tamaño normal. Grandes vasos mediastínicos de trayecto y calibre normales. Linfonodos mediastínicos levemente aumentados de tamaño. Esqueleto torácico sin lesiones traumáticas ni infiltrativas evidentes. El estudio con medio de contraste no muestra alteraciones patológicas.
Impresión: Focos de vidrio esmerilado y relleno alveolar derecho con aspecto de un compromiso infeccioso. Moderado a severo derrame pleural izquierdo. Atelectasia pasiva en el lóbulo inferior izquierdo y língula